Tomografía computada de tórax

Hallazgos:
Vía aérea principal permeable. No se observa focos de condensación. Prácticamente ha desaparecido el nódulo del segmento apicoposterior del lóbulo superior izquierdo. Los restantes nódulos previamente descritos son de similar tamaño. No han aparecido nuevos nódulos. Tenues patrón de atenuación en mosaico pulmonar bilateral, menos evidente que en estudio previo. Focos de engrosamiento pleural bilaterales sin cambios. No se observa derrame pleural. Grandes vasos mediastínicos de calibre y trayecto conservados. Defectos de llene excéntricos en ramas arteriales pulmonares lobar y segmentarias inferiores izquierdas compatibles con trombos. Corazón de tamaño normal. Calcificaciones de arterias coronarias. Linfonodos mediastínicos levemente aumentados de tamaño, sin cambios. Lesiones óseas escleróticas del esqueleto torácico, sin cambios. Reservorio de quimioterapia en pared torácica anterior izquierda con catéter con extremo en aurícula derecha.

Impresión:
Nódulos pulmonares bilaterales, con desaparición del nódulo del lóbulo superior izquierdo y estabilidad en tamaño de los restantes nódulos. Adenopatías mediastínicas y lesiones escleróticas óseas sin cambios. Tromboembolismo pulmonar lobar y segmentario izquierda de aspecto no reciente. Ateromatosis coronaria.